Informe de TC de tórax
Descripción de hallazgos: Aorta torácica permeable, con placas de ateroma parietales parcialmente calcificadas, sin imágenes espontáneamente hiperdensas ni flap de disección. En la aorta descendente torácica, a nivel del ostium de la vena pulmonar inferior izquierda, se identifica una dilatación focal de la pared aórtica hacia lateral, que mide aproximadamente 12 mm. Con profundidad de 6 m, sin hematoma mural ni periaortico asociados. Las medidas aproximadas de la raíz de la aorta son (en mm): Anillo: 22 Senos: 30 Union s-t: 28 Ascendente: 30 Troncos supraaórticos de calibre normal, levemente elongados y con algunas placas de ateroma parietales. Tronco de la arteria pulmonar permeable y de calibre normal. Corazón aumentado de tamaño, principalmente a expensas de las cavidades izquierdas. Extensa calcificaciones en arterias coronarias. Cambios postquirúrgicos de revascularización miocárdica, con puente aortocoronario a arteria circunfleja y de LIMA sobre DA, los que se encuentran permeables. Electrodos epipericárdicos. Linfonodos mediastínicos de tamaño normal. Vía aérea principal permeable. No se observa imágenes de condensación, derrame pleural ni neumotórax. Escasos focos de enfisema paraseptal y centrolobulillar en los lóbulos superiores. Alambres de cerclaje esternales que impresionan continuos.
Impresión: Dilatación focal de aorta descendente torácica, sin hematoma mural asociado. Ateromatosis cálcica aórtica, de troncos supraaórticos y de arterias coronarias. Signos de cirugía de revascularización miocárdica. Cardiomegalia. Enfisema pulmonar. /addendum 21-Oct-13 Addendum creado por [NOMBRE] Addendum: En el segundo párrafo dice: con profundidad de 6 m. Debe decir: con profundidad de 6 mm.